Informe de TC de tórax

Hallazgos:
Tráquea y bronquios permeables. En el parénquima se observan signos de enfermedad pulmonar caracterizada por opacidades lineales, irregulares, nódulos y focos de relleno alveolar, estos últimos de predominio subpleural y más destacados en las regiones superiores. En el lóbulo inferior izquierdo se observa atelectasia, que se dispone adyacente al contorno de la aorta descendente. Estas condensaciones en ventana mediastínica tienen aumento de densidad de hasta 100 UH. No se observan nódulos pulmonares sospechosos. Discreto derrame pleural izquierdo. Dilatación de aorta ascendente y descendente. La porción tubular de la aorta ascendente mide 6,2 cm y la descendente 4,3 cm. Gruesas calcificaciones parietales aórticas en el cayado. Corazón aumentado de tamaño. Pericardios sin alteraciones. Linfonodos mediastínicos de tamaño normal, algunos de ellos aumentados de atenuación. Aumento difuso de densidad del parénquima hepático. No se observa lesiones óseas destructivas.

Impresión:
Compromiso pulmonar difuso compatible con toxicidad por Amiodarona. Derrame pleural izquierdo leve. Aneurisma de aorta torácica, mayor en la aorta ascendente.